TOMOGRAFÍA COMPUTADA DE TÓRAX

HALLAZGOS:
Adecuado contraste de arteria pulmonar y ramas segmentarias. No se observan defectos de llene sugerentes de trombos. Arteria pulmonar a nivel de la bifurcación de calibre normal, mide 24 mm. Cámaras cardiacas de tamaño normal, sin desviación de septo y con relación VD/VI menor a 1. Aumento de grosor de la pared del ventrículo izquierdo, especialmente a nivel del septo. Calcificaciones en el plano valvular mitral. Grandes vasos mediastínicos de trayecto y calibre normales. Árbol tráqueo-bronquial principal permeable. Pulmones bien insuflados, sin imágenes de condensación. No se observa derrame pleural ni neumotórax. No se observa linfonodos mediastínicos aumentados de tamaño. Imagen nodular hipodensa de 19 mm en el parénquima renal derecho.

IMPRESIÓN DIAGNÓSTICA:
Examen sin evidencias de tromboembolismo pulmonar. Hipertrofia ventricular izquierda. Calcificaciones de la válvula mitral. Lesión focal hipodensa renal derecha.